Informe de TC de tórax
Descripción de hallazgos: Tráquea y bronquios principales permeables. Escasa secreción en el lúmen traqueal. Engrosamiento pleural derecho asociado a imagen de ocupación del espacio aéreo de ubicación subpleural, de aspecto cicatricial. Existe una gruesa arteria diafragmática inferior, que aporta vascularización a la región subpleural de esta alteración. Los segmentos posteriores y lateral del lóbulo inferior se observan algunas opacidades lineales sub pleurales y dilatación bronquial, también se aspecto secuelar. Bandas lineales de aspecto residual en la língula. Pequeño nódulo pulmonar en el segmento apical del lóbulo superior derecho de 3 mm de diámetro. Grandes vasos de configuración y calibre conservado. Ateromatosis aórtica y de arterias coronarias. Corazón de tamaño normal. No se observa linfonodos hiliares o mediastínicos aumentados de tamaño. Glándulas supra renales normales.
Impresión: Alteraciones de aspecto cicatricial en el lóbulo inferior derecho. Pequeño nódulo pulmonar apical derecho de aspecto tomográfico indeterminado. Ateromatosis aórtica y de arterias coronarias.